Descripción de hallazgos:
Tráquea y bronquios permeables, de calibre conservado. Traqueocele derecho. Secreciones en la tráquea. En el segmento anterior del lóbulo superior derecho se observan varias opacidades nodulares, la mayor de ellas de 19 mm de diámetro, lobulada, con broncograma aéreo en su interior. Se asocian a otras imágenes lineales gruesas, algunas de las cuales impresionan ubicarse en el interior de la vía aérea. Cambios cicatriciales en el segmento anterior adyacente a los nódulos descritos, con ascenso de la cisura menor. En el resto del parénquima no se observan nódulos sospechosos ni focos de condensación. Opacidades hipoventilatorias posteriores bilaterales. Grandes vasos de trayecto y calibre conservado. Corazón de tamaño normal. Pericardio sin alteraciones. Linfonodos hiliares y mediastínicos de tamaño normal.

Impresión:
Nódulos pulmonares derechos que dado los antecedentes pueden corresponder a lesiones secundarias. Se sugiere considerar correlación histológica.